TC de tórax
Descripción de hallazgos: Vía aérea principal permeable. No se observan focos de condensación pulmonares ni nódulos sospechosos. Atelectasias lineales bibasales. No se observa derrame pleural ni neumotórax. Corazón de tamaño normal. Calcificaciones de las arterias coronarias. No se observa derrame pericárdico. Grandes vasos mediastínicos de trayecto y calibre normal. En el lumen del aspecto anterior de la vena cava superior se observa una imagen cilíndrica densa de 41 mm de longitud. Vena yugular interna izquierda permeable y de calibre conservado. No se visualiza la vena yugular interna derecha. Vena subclavia izquierda permeable, con leve disminución de calibre hasta 5 mm en su paso subclavicular. Vena subclavia derecha permeable y de calibre conservado. Venas braquiocefálicas permeables. Leve disminución de calibre de la desembocadura de la vena braquiocefálica derecha en la vena cava superior, de 8,7 mm. Venas cava superior e inferior permeables y de calibre conservado. No se observan linfonodos aumentados de tamaño. Esqueleto torácico presenta alteración difusa de la densidad, compatible con nefropatía crónica, con secuelas de fracturas costales y acuñamiento de cuerpos vertebrales dorsales medios e inferiores. Tiroides aumentada de tamaño con nódulo derecho calcificado.
Impresión diagnóstica: Signos de trombosis venosa crónica yugular interna derecha y estenosis focal de vena subclavia izquierda. Cuerpo extraño endoluminal en vena cava superior, posiblemente fragmento de catéter. Ateromatosis coronaria. Bocio.